TC de tórax
Descripción de hallazgos: Árbol traqueobronquial principal permeable. Múltiples focos de condensación bilaterales, algunos circunscritos por vidrio esmerilado, otros de márgenes netos, de distribución peribroncovascular, con compromiso de todos los lóbulos pulmonares, de predominio medio superior asociados a leve retracción del parénquima adyacente, la condensación ubicada en el segmento posterior de lóbulo superior derecho en íntimo contacto con la cisura mayor. Leve enfisema centrolobulillar. No se observan signos de enfermedad pulmonar intersticial. Leve derrame pleural bilateral, mayor a derecha. Algunos nódulos pequeños centrolobulillares periféricos bilaterales. Corazón aumentado de tamaño a expensas de cámaras cardíacas izquierdas. Ateromatosis aórtica, de vasos supraaórticos y coronarias. No se observan linfonodos mediastínicos mayores de 10 mm. Esqueleto torácico sin lesiones destructivas. Algunos cambios degenerativos en la columna dorsal. Pequeña hernia hiatal.
Impresión: Condensaciones multifocales bilaterales. Por su morfología y distribución, considerar diagnósticos alternativos a la infección, como por ej., neumonía organizada o vasculitis. Leve derrame pleural bilateral. Pequeños nódulos pulmonares bilaterales, de naturaleza indeterminada. Cardiomegalia. Leve enfisema pulmonar. Ateromatosis aórtica, de vasos supraaórticos y coronarias. Pequeña hernia hiatal.